Informe de TC de tórax
Hallazgos: Árbol tráqueo-bronquial principal permeable. No se observan focos de condensación. Persiste nódulo en vidrio esmerilado de 5 mm en segmento posterior del lóbulo superior derecho (imagen 103), de menor densidad que en el estudio previo. Ha desaparecido el nódulo de similares características del mismo lóbulo del examen previo. El resto de los nódulos pulmonares persiste sin cambios al comparar con estudio previo, mide hasta 5 mm. Superficies pleurales y pericardio sin alteraciones. Corazón de tamaño normal. Grandes vasos mediastínicos de trayecto y calibre normal. No se observan linfonodos mediastínicos aumentados de tamaño. Esqueleto torácico sin lesiones traumáticas ni destructivas.
Impresión: No se observan signos de enfermedad pulmonar intersticial. Control de nódulos pulmonares bilaterales de similar tamaño. Uno de los nódulos subsólidos en vidrio esmerilado del LSD se ha resuelto.